Informe de TC de tórax

Hallazgos:
Árbol tráqueo-bronquial principal permeable. Grandes vasos mediastínicos de trayecto y calibre normal. Importante ateromatosis aortica y coronaria. Pulmones bien insuflados. Presenta imágenes de árbol en brote y condensación confluentes en segmentos basales lateral y posterior y segmento superior del lóbulo inferior derecho. No se observa derrame pleural. Engrosamiento concéntrico de la pared esofágica en su tercio medio. No se observa linfonodos mediastínicos aumentados de tamaño. Corazón aumentado de tamaño. Sondas de marcapaso indemnes.

Impresión:
Condensación de lóbulo inferior derecho, con imágenes de diseminación broncogénica compatible con proceso infeccioso. Engrosamiento de la pared esofágica. Se sugiere estudio dirigido. Importante ateromatosis aortica y coronaria.